TC DE TÓRAX

HALLAZGOS:
Árbol traqueo-bronquial principal permeable. Banda atelectásica basal derecha. Pulmones sin imágenes de condensación. Nódulo sólido subpleural de 4 mm en el segmento basal lateral del lóbulo inferior izquierdo (imagen 229) y de hasta 3 mm en los segmentos laterales de la língula (imagen 163 y 175). No se observa derrame pleural ni neumotórax. Corazón de tamaño normal. No se identifica derrame pericárdico. Grandes vasos mediastínicos de trayecto y calibre normales. No se observan linfonodos mediastínicos aumentados de tamaño. Secuelas de fracturas costales en los arcos posteriores de la 6º y 7ª costilla. Engrosamiento parietal concéntrico no estenosante del esófago distal, con una adenopatía periesofágica de 7 mm de diámetro menor. Nódulo tiroideo hipodenso en el lóbulo izquierdo de 9 mm.

IMPRESIÓN:
Engrosamiento parietal de aspecto neoplásico del esófago distal. Nódulos pulmonares izquierdos, inespecíficos. Nódulo tiroideo izquierdo.